Hallazgos: Vía aérea central principal permeable. No identifico imágenes de condensación. No se observan nódulos pulmonares sospechosos. Bandas atelectásicas, opacidades en vidrio esmerilado y engrosamiento septal en relación a derrame pleural bilateral. Moderado derrame pleural bilateral, con densidad líquido y sin signos de loculación. Corazón de tamaño normal. No se observa derrame pericárdico. Calcificaciones coronarias en DA. Grandes vasos mediastínicos de calibre conservado. Tronco de la arteria pulmonar de calibre normal. Múltiples adenopatías mediastínicas e hiliares bilaterales, con un conglomerado adenopático de mayor tamaño y confluente en mediastino anterior, que contacta parte del arco aórtico, vena innominada y tronco arterioso braquiocefálico y que mide 55 x 37 mm en su diámetros axiales principales. También se identifican múltiples adenopatías axilares, retropectorales y cervicales bilaterales de hasta 29 mm y otras adenopatías más pequeñas retrocrurales y epipericárdicas bilaterales y paravertebrales derechas. Esqueleto torácico sin lesiones infiltrativas evidentes. Aumento de atenuación y un grosor del plano dermo-epidérmico y celular subcutáneo de la pared toracoabdominal, de aspecto congestivo.
Impresión: Conglomerado adenopático mediastínico y múltiples adenopatías hiliares, retrocrurales, cervicales, axilares y también mediastínicas bilaterales, acorde con antecedente de enfermedad linfoproliferativa. Derrame pleural bilateral moderado. Ateromatosis coronaria.